Hallazgos: Tronco y ramas de arteria pulmonar permeables, sin evidencia de tromboembolismo. Aorta torácica de calibre normal, aorta, sin alteraciones. No se observan adenopatías mediastínicas. No hay derrame pleural ni pericárdico. En imagen de abdomen superior se observa múltiples lesiones de baja densidad hepática compatible con quistes. No se demostró adenopatías hiliares ni mediastínicas. Tráquea y grandes bronquios permeables, de calibre normal. Parénquima pulmonar adecuadamente insuflado, sin imagen de condensación, ni nódulos.
Impresión: Examen negativo para tromboembolismo pulmonar.